DESCRIPCIÓN DE HALLAZGOS: Árbol traqueo-bronquial principal permeable. Pulmones adecuadamente insuflados, sin imágenes de condensación, derrame pleural ni neumotórax. Ya no se observa el nódulo pulmonar sólido con halo en vidrio esmerilado presente en el segmento apicoposterior del lóbulo superior izquierdo del estudio previo. Tampoco se observa otros nódulos Superficies pleurales y pericardio sin alteraciones. Corazón de tamaño normal. Grandes vasos mediastínicos de trayecto y calibre normales. No se observa linfonodos mediastínicos aumentados de tamaño. Esqueleto torácico sin lesiones.
IMPRESIÓN: Examen sin signos de diseminación en el tórax.